TC DE TÓRAX
DESCRIPCIÓN DE HALLAZGOS: Vía aérea central permeable. No observo focos de condensación. No han aparecido nódulos sospechosos. Persisten algunas imágenes de enfisema paraseptal y centrolobulillar aisladas. No observo derrame pleural ni engrosamientos pleurales. Corazón de tamaño normal. No observo derrame pericárdico ni engrosamientos. Vasos mediastínicos de calibre y trayecto normales. Ateromatosis aórtica de predominio calcificado. No observo linfonodos mediastínicos ni hiliares aumentados de tamaño. Esqueleto torácico sin lesiones óseas traumáticas ni destructivas.
IMPRESIÓN: Examen sin evidencias de diseminación intratorácica. Leve enfisema pulmonar, sin cambios respecto a examen previo.